TC de tórax
Hallazgos: Cambios post-quirúrgicos de recambio valvular aortico, con esternotomia media y alambres de sutura continuos. Árbol traqueo-bronquial principal permeable. Pulmones adecuadamente insuflados, sin imágenes de condensación ni nódulos mayores a 3 mm. Superficies pleurales y pericardio sin alteraciones. Aumento del tamaño cardiaco. Se observa electrodos epipericárdicos. Grandes vasos mediastínicos de trayecto normal. La aorta ascendente presenta un diámetro de 44 mm. No se observan linfonodos mediastínicos aumentados de tamaño. Esqueleto torácico sin lesiones.
Impresión diagnóstica: Cambios post-quirúrgicos de recambio valvular aórtico. Cardiomegalia. Dilatación de la aorta ascendente.